Tomografía computada de tórax

Hallazgos:
Árbol tráqueo-bronquial principal permeable, presenta pequeña cantidad de secreciones en su interior. Grandes vasos mediastínicos de trayecto y calibre normal. Pulmones bien insuflados, sin imágenes de condensación. Existen varios nodulos pulmonares solidos bilaterales, los mayores de 10 a 11 mm de diámetro. . No se observa derrame pleural. No se observa linfonodos mediastínicos aumentados de tamaño. Corazón de tamaño normal. En ventana ósea destacan lesiones blasticas en relacion a varios cuerpos vertebrales toracicos

Impresión:
Multiples nodulos pulmonares bilaterales y lesiones óseas blasticas, compatibles con metástasis,